TC DE TÓRAX
HALLAZGOS: Adecuado contraste de la arteria pulmonar y sus ramas, no se observa defectos de llenado sugerentes de trombos. El tronco arteria pulmonar de calibre normal. Corazón de tamaño normal, no se observa derrame pericárdico. Aorta de calibre normal. Pequeño calibre de la vena yugular interna derecha. No se observa derrame pleural ni adenopatías mediastínicas. Algunos linfonodos hiliares bilaterales levemente aumentados de tamaño hasta 8 mm. Vía aérea principal permeable. Secreciones en el bronquio fuente derecho. Engrosamiento difuso de las paredes bronquiales. Patrón micronodular centrolobulillar en vidrio esmerilado difuso, con predominio en los lóbulos inferiores, asociado pequeños focos periféricos de relleno alveolar y vidrio esmerilado en el lóbulo superior izquierdo, lóbulo medio y lóbulos inferiores. No se observa nódulos pulmonares de morfología sospechosa. Sin lesiones óseas de carácter agresivo.
IMPRESIÓN: Sin evidencias de tromboembolismo pulmonar. Signos de bronquiolitis infecciosa bilateral.